TC de tórax
Descripción de hallazgos: Raíz aórtica de morfología tricúspide y calibre normal. Aorta torácica ascendente de calibre normal, sin alteraciones parietales significativas, con un diámetro máximo de 34 mm. Arco aórtico de calibre normal, mide hasta 25 mm y presenta algunas ateromatosas hipodensas parcialmente calcificadas. La aorta descendente se observa elongada y dilatada en sus tres tercios, con ateromatosis y placas parietales hipodensas irregulares que no determinan estenosis significativas. Su diámetros aproximados son 55 mm, 61mm y 45 mm en sus tercios proximal, medio y a nivel de la unión toracoabdominal respectivamente. No identifico flaps de disección ni cambios inflamatorios perivasculares evidentes. Normal origen de los troncos coronarios. Troncos supraaórticos permeables y de calibre habitual, con placas ateromatosas en tronco arterioso braquiocefálico, sin determinar estenosis significativa. Como variante anatómica la arteria carótida común izquierda nace desde el tronco arterioso. Tronco de la arteria pulmonar de calibre normal. Corazón de tamaño conservado. Calcificaciones en vasos coronarios. Pericardio fino, sin derrame. No se observa derrame pleural. Vía aérea central principal permeable. Parénquima pulmonar sin focos de condensación ni nódulos pulmonares sospechosos. Bandas atelectásicas adyacentes a la aorta elongada. Linfonodos mediastínicos de tamaño normal. Esqueleto torácico sin lesiones de aspecto agresivo evidentes.
Impresión: Aneurisma de la aorta torácica descendente parcialmente trombosado (diámetro máximo 6,1 cm). Enfermedad ateromatosa aórtica, coronaria y de vasos supraaórticos.